TC de tórax

Hallazgos:
Cambios postquirúrgicos de cirugía de revascularización miocárdica, identificando. By-pass Puente Ao - Circunfleja, Ao-DP (CD) y LIMA - DA, que impresionan permeables. CD solo visualizada en su tercio proximal en este estudio no dirigido. En mediastino anterior se identifica una pequeña colección situada anterior a los grandes vasos, particularmente al tronco de la arteria pulmonar y que mide 44 x 23 x 33mm en sus ejes axiales y cefalocaudal mayores respectivamente. No se identifican burbujas de gas en su espesor ni neumomediastino. Suturas de esternotomía en línea media continuos, con adecuado afrontamiento esternal, no identificando colecciones de las partes blandas de la pared torácica anterior. Clips de revascularización miocárdica en mediastino. Vía aérea principal permeable. No se observa focos de condensación categóricos. Las opacidades en vidrio esmerilado de las regiones apicales descritas en estudio previo se han resuelto. Los otros pequeños nódulos sólidos de hasta 4 mm bilaterales, sin cambios Bandas atelectásicas basales, agregándose en pulmón izquierdo atelectasia subsegmentaria en segmento anterior del lóbulo superior y de los segmentos basal posterior y lateral del lóbulo inferior. Ha aparecido leve derrame pleural izquierdo y leve derrame pericárdico. Mínimo enfisema pulmonar paraseptal. Grandes vasos mediastínicos de calibre normal. Ateromatosis aórtica y de vasos supraaórticos. Corazón de tamaño normal. Calcificaciones en arterias coronarias y del plano valvular aórtico. Leve aumento de tamaño del linfonodos mediastínicos posiblemente reactivos, no superando los 10 mm. No se observan lesiones óseas infiltrativas evidentes. En segmentos visualizados del abdomen se identifica dilatación moderada de la pelvis renal derecha, con cálculos de hasta 6 mm.

Impresión diagnóstica:
Cambios postquirúrgicos de revascularización miocárdica reciente, identificando una colección mediastínica anterior. Se ha agregado leve derrame pleural izquierdo y leve pericárdico. Se han resuelto las opacidades nodulares en vidrio esmerilado. Los pequeños nódulos pulmonares sólidos bilaterales permanecen sin cambios. Mínimo enfisema pulmonar. Ateromatosis aortocoronaria y de vasos supraaórticos Nefrolitiasis e hidronefrosis derecha, que dado el contexto considerar también evaluar dirigidamente.